Tomografía computada de tórax

Hallazgos:
Árbol traqueo bronquial principal permeable. Parénquima pulmonar de estructura normal, sin focos de condensación ni nódulos pulmonares. Superficies pleurales sin alteraciones. No se observa derrame pleural. Grandes vasos mediastínicos sin alteraciones. Corazón de tamaño normal. Pericardio sin alteraciones. Linfonodos mediastínicos de tamaño normal. Esqueleto toráxico sin alteraciones.

Impresión:
Examen sin hallazgos de significado patológico.